TC de tórax
Antecedentes: Leucemia mieloide aguda secundaria a mielofibrosis. Se solicita tomografía previa al inicio de quimioterapia. Covid 19 positivo reciente. No se cuenta con exámenes previos. Hallazgos Árbol traqueo bronquial principal permeable. Discreto engrosamiento difuso de las paredes bronquiales. No se observa focos de condensación. Algunos nódulos en vidrio esmerilado centrolobulillares en el lóbulo medio y, en menor medida, en lóbulos superior e inferior derechos. Nódulo sólido, ovalado de 8 mm en el segmento anterior del lóbulo superior derecho (206). Atelectasia de los segmentos basales de los lóbulos inferiores, mayor a izquierda y de la língula. Leve enfisema pulmonar paraseptal. Pequeños quistes pulmonares aéreos aislados, el mayor de 10 mm en el segmento basal anterior del lóbulo inferior derecho. Derrame pleural bilateral, leve a derecha y moderado a izquierda, con densidad de agua, sin signos de loculación. Derrame pericárdico leve. Corazón aumentado de tamaño, a expensas de las cámaras izquierdas. Ateromatosis coronaria. Grandes vasos mediastínicos de calibre y trayectos normales. Ateromatosis aórtica y en troncos supraaórticos. Catéter venoso central de inserción periférica derecho con extremo distal en atrio derecho. No se observan linfonodos hiliares ni mediastínicos aumentados de tamaño. Pequeñas adenopatías supraclaviculares izquierdas. Esclerosis de vértebras cervicales, puede estar en contexto de enfermedad de base. Secuela de fractura del séptimo arco costal lateral izquierdo.
Impresión diagnóstica: Opacidades nodulares centrolobulillares en el pulmón derecho, que pueden ser de origen inflamatorio. Derrame pleural izquierdo moderado y derecho leve. Dilatación de cámaras cardíacas izquierdas. Leve derrame pericárdico. Ateromatosis aórtica y coronaria. Enfisema pulmonar. Pequeñas adenopatías supraclaviculares izquierdas. Nódulo pulmonar del lóbulo superior derecho, de naturaleza indeterminada.